Informe de TC de tórax
Hallazgos: Tráquea y vía aérea central permeable, de calibre normal. Traqueocele postero lateral derecho de alrededor de 18 mm. Extenso enfisema centrolobulillar y paraseptal en ambos pulmones, predominantemente en lóbulos superiores. Condensación en el segmento anterior del lóbulo superior derecho, asociado a áreas de retículo y bronquiectasias por tracción, adyacente a la cisura del lóbulo medio. Numerosos nodulos pulmonares bilaterales, los mayores de 5 mm de diámetro ubicados en el segmento superior del lobulo inferior derecho , basal anterior del lobulo inferior derecho, basal anteromedial del lobulo inferior izquierdo. Corazón de tamaño normal. Grandes vasos mediastínicos de trayecto y calibre conservados. Algunas placas ateromatosas aórticas. No se observa derrrame pericárdico o derrame pleural. No hay signos de neumotórax. No se observan adenopatías mediastínicas.
Impresión diagnóstica: Extenso enfisema. Foco de condensación periférico del lóbulo superior derecho, compatible con neumonía. Se sugiere controlar hasta su total desaparición.